Descripción de hallazgos:
No se identifica vía venosa central derecha descrita en examen previo. Sonda enteral con su extremo infradiafragmático. Pulmones hipoinsuflados. Tráquea y bronquios principales permeables, con algunas secreciones en bronquio fuente derecho. Moderado enfisema centrolobulillar y paraseptal, previamente descrito. Condensación y atelectasia casi completo del lóbulo inferior derecho, con broncograma aéreo. Persiste derrame pleural bilateral, con densidad líquida, de leve mayor cuantía que en examen previo. Persiste leve derrame pericárdico. El resto del examen sin cambios significativos.

Impresión:
Derrame pleural bilateral, de leve mayor cuantía que en examen previo. Condensación y atelectasia en el lóbulo inferior derecho y leve atelectasia pasiva izquierda. Leve derrame pericárdico, sin cambios respecto al control. Resto del examen sin cambios significativos.